TC de tórax
Hallazgos: Árbol traqueo-bronquial principal permeable. Pulmones adecuadamente insuflados, sin imágenes de condensación. No se observa derrame pleural ni pericárdico. Grandes vasos mediastínicos de calibre normal. Pequeña burbuja aérea en el tronco de la arteria pulmonar, probablemente en contexto de cateterización periférica. Linfonodos mediastínicos e hiliares de tamaño normal. Corazón de tamaño normal. No se identifica rasgos de fractura.
Impresión: Examen sin hallazgos patológicos.